TC de tórax

Hallazgos:
Examen técnicamente adecuado, con buena opacificación de la arteria pulmonar y sus ramas. No se observan defectos de llene en el árbol arterial pulmonar compatibles con trombos. Tronco de la arteria pulmonar de 24 mm de diámetro. Cámaras cardiacas de tamaño conservado, con relación VD/VI < 1. Grandes vasos mediastínicos sin alteraciones. No se observan linfonodos mediastínicos aumentados de tamaño. Pericardio sin alteraciones. Árbol traqueo-bronquial principal permeable. Pulmones parcialmente insuflados con pequeñas bandas atelectásicas basales. Pequeño foco de condensación basal derecho, nódulos centrolobulillares y opacidad nodular de 9 mm en LSD derecho. Tenues opacidades en vidrio esmerilado de distribución parcheada, de aspecto inespecífico. No se observan nódulos mayores de 4 mm. Esqueleto torácico sin lesiones traumáticas ni infiltrativas evidentes.

Impresión diagnóstica:
Examen sin evidencias de tromboembolismo pulmonar. Pequeño foco de condensación basal derecho, nódulos centrolobulillares y opacidad nodular, hallazgos que pueden estar en contexto de un cuadro inflamatorio infeccioso.